Descripción de hallazgos: Traquea y bronquios principales permeables de calibre normal. Leve enfisema centro lobulillar asociado a bulas apicales, la mayor de ellas ubicada en el lado izquierdo de 2,4 cm. No se observan focos de condensación. Fina opacidad lineal de aspecto residual en la base izquierda. Superficies pleurales normales. Grandes vasos de configuración y calibre conservado. Linfonodo paratraqueal superior derecho levemente aumentado de tamaño, mide 7 mm. Linfonodo hiliar izquierdo aumentado de tamaño. Linfonodo paracardiaco aumentado de tamaño, de 7 mm. Corazón de tamaño normal. No se observan adenopatías axilares ni en las regiones cervicales inferiores. Esplenomegalia.
Impresión: Enfisema pulmonar. Linfonodos paratraqueal, hiliar izquierdo y paracardiaco levemente aumentados de tamaño.